Informe de TC de tórax

Hallazgos:
Analisis del ventrículo izquierdo: En tres cámaras tiene un diámetro diastólico de 52 mm y un diámetro sistólico de 34 mm. La pared septal mide 7 mm y la pared lateral mide 8 mm. Función global (normalizada): Rango Normal mín Rango Normal máx FE (%) 61 56 78 VFD (mL/m2) 116 47 92 VFS (mL/m2) 45.7 11 31 Masa (gr/m2) 62 70 113 Vol. Sistólico (mL/m2) 46.76 - - Analisis del ventrículo derecho: El ventrículo derecho en cuatro cámaras tiene un diámetro diastólico de 46 mm y un diámetro sistólico de 38 mm. Su pared lateral mide 2 mm. Función global (normalizada): Rango Normal min Rango Normal máx FE (%) 46 47 74 VFD (mL/m2) 143.4 55 105 VFS (mL/m2) 78.26 20 38 Vol. Sistólico (mL/m2) 78.26 - - Las aurículas presentan un área de 25 cm2 a izquierda y a derecha de 22 cm2. Criptas profundas en el tercio basal del VI en la pared septal. Aorta torácica de calibre y trayecto conservados en todos sus segmentos. El origen de las arterias coronarias es normal. No se observa derrame pericárdico. Tronco de la arteria pulmonar dilatado, mide 33 mm de diámetro. Linfonodos mediastínicos de tamaño normal. Superficies pleurales y pericardio sin alteraciones. Árbol traqueo-bronquial principal permeable. Pulmones sin imágenes de condensación ni nódulos sospechosos. Esqueleto torácico sin lesiones infiltrativas. Pectus excavatum, con índice de Haller de 3.3, medido a nivel de la apófisis xifoides. Tilt el esternal de 29° con un ángulo hacia la derecha.

Impresión diagnóstica:
Dilatación biventricular. Pectus excavatum.